Descripción de hallazgos:
Vía aérea y bronquios principales permeables. Se observa bronquiectasias cilíndricas pequeñas en lóbulo medio y língula, algunas con impactación mucosa. Nódulos de 9 mm y 5 mm en segmento lateral del lóbulo medio y de 4 mm en segmento lateral del lóbulo inferior izquierdo, sin cambios significativos respecto a estudio previo. Se observa un nódulo pequeño de 3 mm en el segmento lateral del lóbulo inferior derecho. No se observan imágenes de condensación, derrame pleural ni neumotórax. Vasos mediastínicos de trayecto y calibre normal. No se observan adenopatías mediastínicas. Corazón de tamaño normal. Hernia de Bochdalek izquierda con contenido adiposo.

Impresión diagnóstica:
Nódulos en lóbulo medio e inferior derecho, estables en tamaño que dado su evolutividad se consideran benignos. Pequeñas bronquiectasias bilaterales.